TC de tórax

Hallazgos:
Árbol traqueo-bronquial principal permeable. Pulmones adecuadamente insuflados, sin imágenes de condensación ni nódulos sospechosos (los nodulos pulmonares visibles en examen previo no han variado de tamaño). Leve enfisema centroacinar y patron de atenuación en mosaico. Bandas atelectásicas en el segmento anterior del lóbulo superior derecho. Leve derrame pleural izquierdo, de similar cuantía respecto al previo. Corazón de tamaño normal. Discreto aumento del liquido en receso pericardico superior. Aumento de calibre del tronco de la arteria pulmonar, mide 34 mm. El resto de los grandes vasos mediastínicos de trayecto y calibre normales. Placas de ateroma parcialmente calcificadas de la aorta descendente y de la arteria subclavia izquierda. Lesión nodular heterogénea en el lóbulo tiroideo derecho que mide 3,2 x 4,2 cm en sus ejes axiales. Ascenso del fondo y parte del cuerpo gástrico del tórax a través de una hernia hiatal por deslizamiento. No se observan linfonodos mediastínicos aumentados de tamaño. Fractura por compresión del cuerpo vertebral de L2, que compromete la plataforma superior y disminuye en 50% de su altura. No se observa lesiones óseas destructivas. Espondilosis dorsal.

Impresión:
Leve derrame pleural izquierdo sin cambios. Aumento de calibre del tronco de la arteria pulmonar y patrón de atenuación en mosaico que pudiera traducir hipertensión pulmonar . Enfisema centroacinar leve. Fractura compresiva del cuerpo vertebral de L2. Ateromatosis aórtica. Nódulo tiroideo derecho que se sugiere estudiar dirigidamente con ecotomografía.